Tomografía computada de tórax
Hallazgos: Pulmones poco insuflados y con artefacto de movimiento. Árbol traqueobronquial permeable. Se ha retirado el tubo endotraqueal. No se observan focos de condensación. Opacidad nodular poligonal basal izquierda de 8mm, que no ha variado significativamente. Aumento de las bandas atelectásicas subsegmentarias en ambas bases pulmonares. Se ha hecho evidente el engrosamiento liso de los septos y algunas opacidades en vidrio esmerilado bibasales, de aspecto congestivo. Ha aparecido leve a moderado derrame pericárdico. El derrame pleural bilateral laminar ha aumentado levemente, con pequeño lóculo en relación a la cisura izquierda. El engrosamiento pleural derecho así como la imagen alargada hiperdensa de la pared torácica anterolateral derecha entre el plano cutáneo y la pleura, y luego en relación a la cisura menor, no muestran cambios. Grandes vasos mediastínicos de calibre conservado. Ateromatosis en arco aórtico, en arterias subclavias y vasos coronarios. Corazón sin cambios. No se observan linfonodos mediastínicos aumentados de tamaño en este estudio sin contraste. No identifico lesiones óseas destructivas en el esqueleto torácico. Secuela de fractura del quinto arco costal anterior derecho.
Impresión diagnóstica: Algunos signos de congestión pulmonar. Ha aparecido leve a moderado derrame pericárdico. Derrame pleural laminar bilateral que ha aumentado levemente. Ateromatosis aortocoronaria y de vasos supraaórticos.